Tomografía computada de tórax
Hallazgos: Árbol traqueo bronquial principal permeable. Pulmones adecuadamente insuflados. No se observa foco de condensación. Nódulo pulmonar completamente calcificado de 4mm (imagen 145) en el segmento superior del LII, benigno. Nódulo sólido con calcificación excéntrica en el segmento apicoposterior de lóbulo superior izquierdo de 5 mm (imagen 55). Engrosamiento pleuroparenquimatoso apical posterior derecho. Superficies pleurales y pericárdica sin alteraciones. Corazón de tamaño levemente aumentado, con crecimiento de la aurícula izquierda. Calcificación de anillo valvular mitral. Grandes vasos mediastínicos de trayecto y calibre normales. El tronco de la arteria pulmonar mide 22mm. Ateromatosis cálcica de vasos supraaórticos y aorta. Leve dilatación de arterias bronquiales desde aorta descendente proximal, se dirigen fundamentalmente al hilio pulmonar derecho. No se observa linfonodos mediastínicos o hiliares aumentados de tamaño. Nódulo mamario izquierdo de hasta 29 mm en la región retroareolar. Adenopatías axilares izquierdas agrupadas de hasta 42 mm. Esqueleto óseo sin lesiones de aspecto infiltrativo. Callo óseo en relación al arco posterior de la 8º y 9º costillas derechas. Secuelas de fracturas en elementos posteriores derechos de cuerpos vertebrales dorsales medios y en escápula derecha. Marcapasos en hemitórax anterior izquierdo, con extremos de electrodos en aurícula derecha y VD. Pequeño nódulo sólido de 11 mm en el plano adiposo subcutáneo de la región paraesternal derecha, contacta plano muscular, inespecífico.
Impresión: Nódulo mamario izquierdo de aspecto neoplásico, concordante con diagnóstico de referencia, asociado a adenopatías axilares ipsilaterales. Pequeño nódulo pulmonar de lóbulo superior izquierdo, de naturaleza indeterminada. Ateromatosis aortocoronaria. Cardiomegalia.